TC de tórax

Hallazgos:
Derrame pleural bilateral de moderada cuantía. Ha disminuido significativamente con respecto a examen previo. No se observa realce de las hojas pleurales con el medio de contraste. Calcificaciones pleurales bilaterales, comprometiendo pleura diafragmática. El foco de condensación del lóbulo superior derecho no ha experimentado cambios significativos. Se ha sumado pequeño foco de atenuación en vidrio esmerilado lingular. Lesiones de aspecto cicatricial en el vértice de ambos lóbulos superiores, asociados a bronquiectasias varicosas. No se identifican nódulos sospechosos. Leve enfisema paraseptal y trazas de enfisema centroacinar. Corazón con crecimiento auricular izquierdo. No se identifica derrame pericárdico significativo. Calcificaciones en arterias coronarias. Dilatación aórtica hasta aorta descendente proximal donde se observa gran trombo mural. No se observan linfonodos mediastínicos aumentados de tamaño. Ginecomastia bilateral. Catéter venoso central yugular derecho y marcapasos en región pectoral derecha con electrodos en cámaras cardiacas, sin cambios de posición.

Impresión:
Disminución del derrame pleural bilateral. Calcificaciones pleurales posiblemente por exposición a Asbesto. Focos de condensación del lóbulo superior derecho sin cambios significativos.. Aneurisma de la aorta ascendente, arco aórtico y descendente proximal.